Descripción de hallazgos:
Árbol traqueo-bronquial principal permeable. No se observa imágenes de condensación. Pequeños nódulos calcificado en lóbulos inferiores, benignos. No se observa nódulos sospechosos. Fina banda atelectásica en segmento lingular. Superficies pleurales y pericardio sin alteraciones. Corazón de tamaño normal. Grandes vasos mediastínicos de trayecto y calibre normales. Ateromatosis coronaria. No se observa linfonodos mediastínicos aumentados de tamaño. Esqueleto torácico sin lesiones traumáticas ni infiltrativas evidentes. Foco de enostosis en T5. Espondilosis dorsal. Pequeña hernia hiatal por deslizamiento. Pequeños nódulos hipodensos hepáticos en el lóbulo izquierdo de aspecto quístico.

Impresión diagnóstica:
Ateromatosis coronaria. Pequeña hernia hiatal.